Hallazgos:
Árbol traqueobronquial principal permeable. Pequeños tapones mucosos aislados de bronquios subsegmentarios apical y posterior derecho y lingular. No se observa focos de condensación ni nódulos sospechosos. Finas bandas atelectásicas medial del LM, basal posterior derecha y anteromedial izquierda de LI, asociadas a bronquiolectasias por tracción, de aspecto crónico. Superficies pleurales y pericardio sin alteraciones. Corazón de tamaño normal. Grandes vasos mediastínicos permeables, de trayecto y calibre normal. Placas de ateroma calcificadas de la aorta y arterias coronarias. No se observa adenopatías mediastínicas ni hiliares. Fractura por aplastamiento de cuerpo vertebral T8, T9, T11, T12 y L2.

Impresión diagnóstica:
Ateromatosis aortocoronaria. Fractura de cuerpos vertebrales.